DESCRIPCIÓN DE HALLAZGOS: Arbol traqueo-bronquial principal permeable. Se observa algunas bronquiectasias cilindricas e imagenes de impactación mucosa de via aérea. Parenquima pulmonar sin imagenes de fibrosis. En el lobulo medio se identifica cuatro nodulos pulmonares solidos entre 2 y 4 mm de diámetro. En el lobulo inferior izquierdo se identifica al menos 7 nodulos solidos con diámetros entre 3 y 6 mm. Nódulo solido periferico de 5 mm en el segmento basal lateral del lobulo inferior derecho. Grandes vasos medistínicos de trayecto y calibre normal. Ateromatosis cálcica de aorta descendente y cayado. No se observan linfonodos aumentados de tamaño. Corazón de tamaño normal. Superficies pleural y pericárdica de aspecto conservado. No se observa derrame pleural. Esqueleto torácico sin alteraciones. Nodulos hepaticos hipodensos con aspecto de quistes, el mayor de aproximadamente 7 cm de diámetro en el lóbulo derecho.
IMPRESIÓN: Sin evidencia de fibrosis pulmonar Pequeños nódulos pulmonares de naturaleza indeterminada..